Tomografía computada de tórax

Antecedentes:
Cardiopatía coronaria. Enfermedad tres vasos. Examen preoperatorio.

Hallazgos:
Tráquea y bronquios permeables. No se observan focos de condensación o nódulos mayores de 4 mm. Superficies pleurales normales. Aorta torácica y arteria pulmonar de calibre conservado. Placas de calcio en el cayado y aorta descendente. En la aorta ascendente no se observan placas de calcio. Algunas calcificaciones en arterias coronarias. Corazón de tamaño normal. Linfonodos hiliares y mediastínicos normales. La pared libre del VD se encuentra mas de 2 cm de el cuerpo esternal.

Impresión diagnóstica:
Aterosclerosis aórtica y coronaria.